TC DE TÓRAX

DESCRIPCIÓN DE HALLAZGOS:
Tráquea y bronquios principales permeables. Pulmones adecuadamente insuflados, sin imágenes de condensación ni nódulos. Superficies pleurales y pericardio sin alteraciones. Corazón de tamaño normal. Grandes vasos mediastínicos de trayecto y calibre normales. No se observan linfonodos mediastínicos aumentados de tamaño. Nódulos hipodensos en el lóbulo tiroideo izquierdo de hasta 13 mm. Esqueleto torácico sin lesiones traumáticas, ni destructivas evidentes.

IMPRESIÓN DIAGNÓSTICA:
Pequeños nódulos tiroideos izquierdos que pueden ser mejor caracterizados con ultrasonido. Resto sin hallazgos significativos.